TOMOGRAFÍA COMPUTADA DE TÓRAX
DESCRIPCIÓN DE HALLAZGOS: Árbol traqueo-bronquial principal permeable. Leve engrosamiento bronquial difuso. No se observa foco de condensación. Persisten sin cambios el nódulo poligonal en la cisura menor y el nódulo subpleural en el segmento basal lateral del lóbulo inferior izquierdo (imagen 251), sugerentes de linfonodos. No se han agregado nuevos nódulos. No se observa derrame pleural ni pericardico. Corazón de tamaño normal. Grandes vasos mediastinicos de calibre conservado. Placas de ateroma aorticas. Reservorio de quimioterapia en región pectoral derecha con extremo distal de catéter en vena cava superior. No se observan linfonodos mediastínicos mayores de 10 mm. En el esqueleto torácico no se observan lesiones óseas destructivas.. Bocio mulitnodular sin cambios. Pequeña hernia hiatal por deslizamiento y diafragmática posterior derecha con contenido adiposo.
IMPRESIÓN DIAGNÓSTICA: Examen sin evidencia de diseminación torácica de primario conocido. Resto sin variaciones.